INFORME DE TC DE TÓRAX
HALLAZGOS: Árbol tráqueo bronquial principal permeable. Importante escoliosis que determina deformidad de la caja torácica. Pequeños focos periféricos de fibrosis en la región medial del lóbulo inferior izquierdo en relación a osteofitos vertebrales. No observo signos de una enfermedad pulmonar difusa, masas pulmonares ni nódulos sospechosos. Aorta torácica elongada y con leve calcificación. Corazón de tamaño normal. Arteria pulmonar de calibre conservado, permeable en su región central. No observo derrame pleural ni pericárdico.
IMPRESIÓN: Pequeños focos de fibrosis en relación a osteofitos vertebrales. Ateromatosis aorto coronaria.